TC de tórax

Hallazgos:
Árbol traqueo-bronquial principal permeable. No se observa focos de condensación. Dos nódulos pulmonares subsólidos, uno ubicado en segmento apicoposterior del lóbulo superior izquierdo de 8 mm (imagen de 61), otro de 9 mm ubicado en segmento basal posterior del lado del lóbulo inferior izquierdo (imagen 256). Nódulo de 3 mm en segmento anterior del lóbulo superior izquierdo (imagen 69). Nódulos de 2 mm en segmento anterior de lóbulo superior derecho (imagen 82) y basal posterior del lóbulo inferior izquierdo (imágenes 203 y 239). Pequeño nódulo de 3 mm en el segmento basal anterior del lóbulo inferior derecho (imagen 193). Superficies pleurales y pericardio sin alteraciones. Corazón de tamaño normal. Calcificación coronaria. Grandes vasos mediastínicos del trayecto y calibre normales. Pequeña calcificación parietal aislada en aorta descendente. No se observa linfonodos mediastínicos aumentados de tamaño. Masa sólida hipovascular de 33 x 24 mm en la región cervical inferior de izquierda, con algunos linfonodos satélite adyacentes de hasta 10 mm. Pequeñas lesiones escleróticas costales, principalmente en 7° arco costal posterior de la costilla derecha y tenues imágenes hipodensas nodulares en el esternón y en cuerpos vertebrales.. Catéter venoso subclavio derecho con extremo distal en aurícula derecha. Masa sólida renal derecha de 35 mm. Calcificaciones en el seno renal derecho hasta 4 mm.

Impresión diagnóstica:
Masa cervical inferior izquierda, posiblemente adenopatía. Pequeños nódulos pulmonares bilaterales de naturaleza indeterminada. Ateromatosis coronaria. Lesiones óseas escleróticas e hipodensas, inespecíficas. Masa de aspecto neoplásico renal y derecha y nefrolitiasis derecha no obstructiva.